Hallazgos:
Con el examen se comprueba un aumento difuso de tamaño en la glándula tiroides, que presenta un componente intratorácico y determina una leve estenosis de la tráquea en su tercio proximal, con adecuada permeabilidad distal, la tiroides aumentada de tamaño, presenta algunas calcificaciones en el lóbulo izquierdo y hay numerosas adenopatías peritiroideas, especialmente hacia inferior. La aorta torácica presenta abundante calcificación al igual que las arterias coronarias. Corazón de tamaño normal. No hay alteraciones pericárdicas. Esófago torácico de calibre y trayecto normal. El parénquima pulmonar presenta pequeños focos centrolobulillares en vidrio esmerilado en lóbulos superiores , y densidad tomográfica marcadamente inhomogénea, con áreas hipodensas, que resultaron corresponder a áreas de atrapamiento aéreo al realizar estudio espirativo.

Impresión:
Bocio difuso con componente intratorácico y leve estenosis traqueal. Los hallazgos a nivel del parénquima pulmonar plantean como primera posibilidad neumonia instersticial por hipersensibilidad.